Descripción de hallazgos:
Examen técnicamente adecuado, con opacificación apropiada de la arteria pulmonar y sus ramas. Tromboembolismo pulmonar con dilatación del vaso, que compromete la arteria interlobar, con extensión a ramas segmentarias del lóbulo inferior derecho y las ramas para los segmentosanteriores de los lóbulos superiores. Tronco de la arteria pulmonar de 23 mm de diámetro. Cámaras cardiacas de tamaño conservado, con relación VD/VI < 1. Leve cantidad de líquido pericárdico. Aorta permeable. Ateromatosis aórtica parcialmente calcificada, con placa ulcerada y dilatación hasta 32 mm en el arco aórtico, sin cambios. Ateromatosis coronaria y de troncos supraaórticos Árbol traqueo-bronquial principal permeable. Secreciones en el lumen de la tráquea proximal. Se mantiene sin cambios significativos el patrón nodular y micronodular aleatorio difuso pulmonar bilateral. Pequeños focos de condensación triangulares de base pleural en el segmento basal anterior del lóbulo inferior derecho, basal lateral del lóbulo inferior izquierdo y anterior del lóbulo superior derecho. Bandas atelectásicas bilaterales, de predominio bibasal. Pequeño quiste aéreo de 3 mm de pared fina paracisural izquierdo, inespecífico. Derrame pleural laminar bilateral. Adenopatías hiliares derechas de hasta 10 mm y paratraqueales inferiores derechas de hasta 12 mm. Esqueleto torácico sin lesiones de aspecto agresivo.

Impresión diagnóstica:
Tromboembolismo pulmonar agudo bilateral lobar y segmentario, sin signos de sobrecarga ventricular derecha. Pequeños focos de condensación bilaterales, que, por su morfología, pueden corresponder a infarto - hemorragia pulmonar. Patrón nodular pulmonar bilateral compatible con diseminación hematógena de enfermedad infecciosa o neoplásica. Adenopatías mediastínicas e hiliares derechas. Derrame pleural laminar bilateral y leve derrame pericárdico. Ateromatosis aórtica, con placa ulcerada y pequeño aneurisma sacular del arco, sin cambios.